Informe de TC de tórax

Descripción de hallazgos:
Aorta torácica de calibre y trayecto conservados en todos sus segmentos. Extensa enfermedad ateromatosa aortica. Tronco de la arteria pulmonar de 23 mm de diámetro. En este estudio con fase angiografica aortica, no hay imágenes sugerentes de tromboembolismo pulmonar. Corazón aumentado de tamaño. Se aprecia adelgazamiento de la pared ventricular izquierda a nivel del ápex, asociado a dilatación aneurismática del ventrículo izquierdo. Linfonodos mediastínicos de tamaño normal. Pequeño linfonodo calcificado de 8 mm a nivel de la bifurcación de la arteria para el bronquio inferior derecho, inespecífico. Superficies pleurales y pericardio sin alteraciones. Árbol traqueo-bronquial principal permeable. Pulmones adecuadamente insuflados, sin imágenes de condensación ni nódulos, mayores a 3 mm. Pequeña opacidad en el segmento posterior del LSD. Atelectasia subsegmentaria basal izquierda Esqueleto torácico sin lesiones. Leve retrolistesis de L1 sobre L2. Incidentalmente se observa dilatación de la vía biliar intra y extrahepaticas, de hasta 8 mm a nivel del colédoco proximal. No se visualiza la vesícula biliar, clips quirúrgicos en su lecho.

Impresión:
Extensa enfermedad ateromatosa aortica. Secuela de aspecto isquémico en el ventrículo izquierdo, asociado a dilatación aneurismática de este, según lo descrito. Pequeña opacidad en el segmento posterior del LSD, inespecífica. Atelectasia subsegmentaria basal izquierda Dilatación de la vía biliar intra y extrahepaticas, sin un factor obstructivo evidente por este método.